Informe de TC de tórax
Hallazgos: Arbol tráqueo bronquial principal permeable. Se observa traqueostomía y tubo traqueal bien posicionado. Derrame pleural bilateral asociado a atelectasias pasivas bibasales. Corazón de tamaño normal. No se observa derrame pericárdico. Aorta y vena cava permeables. Catéter venoso central subclavio derecho con su extremo en vena cava superior. Linfonodos mediastínicos de tamaño normal. No hay signos de neumotórax.
Impresión: Derrame pleural bilateral de moderada cuantía, asociado a atelectasias bibasales pasivas. No se observan colecciones a nivel torácico.